INFORME DE TC DE TÓRAX

HALLAZGOS:
Tráquea permeable. Conglomerado de adenopatías subcarinales de aproximadamente 5 cm de diámetro, que desplaza e infiltra la carina y pared posterior del bronquio fuente derecho, este último desplazado hacia anterior y disminuido de calibre. Contacta además ampliamente con la pared posterior del bronquio fuente izquierdo y con el esófago sin un claro plano de clivaje con respecto a estas estructuras. Aumento de tamaño de adenopatías paratrqueales inferiores, aorto pulmonares e hiliares derechas. Discreto aumento de grosor de las paredes bronquiales. Leve enfisema pulmonar centro-lobulillar y paraseptal. No se observa focos de condensación ni nódulos. Superficies pleurales y pericardio sin alteraciones. Corazón de tamaño normal. Ateromatosis coronaria. Grandes vasos mediastínicos de calibre y trayecto normal. Ateromatosis aórtica. Esqueleto torácico sin lesiones traumáticas ni destructivas.

IMPRESIÓN:
Conglomerados de adenopatías subcarinales con infiltración de la vía aérea y probablemente del esófago.. Leve enfisema pulmonar. Ateromatosis aórtica y coronaria.